TC de tórax
Hallazgos: CA de colon. Control post quimioterapia. Hallazgos. Vía central principal permeable. No se observa linfonodos mediastínicos aumentados de tamaño. No se observan nódulos pulmonares sospechosos. Cámaras cardíacas de tamaño normal. Pericardio fino. Calcificaciones parietales aórticas y en territorio de arterias coronarias. Catéter de quimioterapia en vena cava superior.
Impresión: Sin evidencia de diseminación intratorácica de su enfermedad de base. Ateromatosis aortocoronario.